Tomografía computada de tórax

Hallazgos:
Traquea y bronquios principales permeables. En ambos pulmones se observan nódulos de distintos tamaños. A derecha el mayor de ellos mide 6 mm. y se ubica en el segmento anterior. A izquierda el mayor de ellos mide 4 mm. y se ubica en el segmento apico posterior. No se observan focos de condensación. Superficies pleurales normales. Grandes vasos de configuración y calibre conservado. Ateromatosis aórtica. No se observan linfonodos hiliares o mediastínicos aumentados de tamaño. Corazón de tamaño normal.

Impresión:
Pequeños nódulos pulmonares bilaterales sospechosos de lesiones metastásicas.